TOMOGRAFÍA COMPUTADA DE TÓRAX

HALLAZGOS:
Árbol traqueo-bronquial principal permeable. Pulmones adecuadamente insuflados, sin imágenes de condensación ni nódulos sospechosos. Superficies pleurales y pericardio sin alteraciones. Corazón de tamaño normal. Calcificación leve del plano valvular aórtico y de arterias coronarias. Grandes vasos mediastínicos de trayecto y calibre normales. Ateromatosis parcialmente calcificada de la aorta y vasos supraaórticos. Catéter venoso central yugular derecho con extremo distal en vena cava superior. No se observan linfonodos mediastínicos ni axilares aumentados de tamaño. Esqueleto torácico sin lesiones infiltrativas ni traumáticas.

IMPRESIÓN DIAGNÓSTICA:
Estudio negativo para neumonía. Ateromatosis aortocoronaria y de vasos supraaórticos. Leve esclerosis calcificada de la valvula aortica.